TC de tórax

Hallazgos:
Árbol traqueo-bronquial principal permeable. Engrosamiento bronquial difuso. Escaso contenido con densidad de partes blandas en tráquea que no se movilizó con la tos, puede corresponder a secreciones. No se observan focos de condensación pulmonar. Enfisema centrolobulillar extenso. Engrosamiento intersticial pulmonar de predominio en los lóbulos inferiores. No se aprecia panalización ni nódulos sospechosos. Finas atelectasias subsegmentarias basales derechas. Sin derrame pleural ni pericárdico. Corazón de tamaño normal. Aorta elongada. Aumento de calibre de las arterias pulmonares principales. Ateromatosis de coronarias, aorta y sus ramas principales. No se observan linfonodos mediastínicos ni hiliares aumentados de tamaño. Esqueleto torácico sin lesiones traumáticas ni infiltrativas evidentes. Hernia hiatal por deslizamiento. Nódulo tiroideo derecho de 6 mm con calcificaciones.

Impresión:
Enfisema pulmonar extenso. Engrosamiento del intersticio pulmonar en ambas bases. Aumento de calibre de las ramas principales de la arteria pulmonar. Ateromatosis coronaria, de la aorta y de sus ramas principales. Hernia hiatal por deslizamiento. Nódulo tiroideo derecho.